TC de tórax

Hallazgos:
Vía aérea principal permeable. Han aparecido focos de condensación rodeados de áreas de vidrio esmerilado, el mayor ubicado en la región posteromedial lóbulo inferior izquierdo, otro en el segmento anterior del lóbulo superior izquierdo asociado a engrosamiento septal y nódulos y otro de morfología nodular de 17 mm en el segmento superior del lóbulo inferior derecho. Quiste aéreo de 7 mm en el segmento basal anteromedial del lóbulo inferior derecho (218). No se observa pericárdico. Líquido pleural laminar izquierdo. No se observa linfonodos mayores de 10 mm. Grandes vasos mediastínicos de trayecto y calibre normal. Ateromatosis cálcica en la aorta descendente. Corazón sin cambios de tamaño. Esqueleto torácico sin lesiones óseas traumáticas ni destructivas. Pequeña hernia hiatal por deslizamiento.

Impresión:
Foco de condensación multifocales, de probable etiología infecciosa, por sus características considerar infección fúngica. Ateromatosis aórtica.